Informe de TC de tórax

Descripción de hallazgos:
Árbol traqueo-bronquial principal permeable. Tubo traqueal a 37 mm de la carina. Sonda enteral avanzada a abdomen. Catéter venoso central derecho, con extremo en vena cava superior. Pulmones hipo insuflados, con atelectasia parcial de los lóbulos inferiores y condensación en segmentos basales . Leve derrame pleural derecho. Corazón de tamaño aumentado, con crecimiento predominante de aurícula derecha.. Grandes vasos mediastínicos de trayecto y calibre normales. Tronco de la arteria pulmonar de calibre normal (30 mm). No se observa adenopatías mediastínicas ni hiliares.

Impresión:
Atelectasia y condensación parcial de lóbulos inferiores. Leve derrame pleural derecho. Cardiomegalia.